INFORME DE TC DE TÓRAX
HALLAZGOS: Aorta torácica de calibre y trayecto normal, el anillo valvular aórtico mide 24 mm, la porción sinusal 27 mm y la unión sino-tubular 30 mm. La aorta ascendente mide 41 mm. El tronco de la arteria pulmonar mide 29 mm. Arco aórtico mide 38 mm de diámetro transverso y la aorta descendente 26 mm de diámetro. Origen convencional de los troncos supraaórticos, no muestran alteraciones en sus segmentos evaluados. Arterias coronarias de origen habitual, sin lesiones significativas proximales. No se observan evidentes trombos en la circulación pulmonar. Corazón de tamaño normal. Ateromatosis aórtica calcificada. Pericardio y superficies pleurales sin alteraciones. Tráquea y bronquios principales permeables. Artefacto de movimiento. Pulmones bien insuflados, sin imágenes de condensación ni nódulos sospechosos. Atelectasias subsegmentarias en lóbulo medio. No se observan linfonodos mediastínicos mayores de 10 mm. No se observan lesiones óseas traumáticas ni destructivas. Esteatosis hepática. Colelitiasis como hallazgo incidental. Quistes renales.
IMPRESIÓN DIAGNÓSTICA: Leve aumento de calibre de la aorta ascendente. Examen sin hallazgos sugerentes de enfermedad aórtica aguda.